INFORME DE TC DE TÓRAX
HALLAZGOS: Árbol traqueo-bronquial principal permeable. No se observa imágenes de condensación. Los nódulos pulmonares en control, ubicados en el LSD (imágenes 142 y 79) y en el segmento ápico - posterior del LSI (imágenes 41 y 49), no muestran cambios significativas. Persisten las opacidades reticulares y bronquiectasias por tracción basales bilaterales, más acentuadas a derecha, sin variaciones. Superficies pleurales y pericardio sin alteraciones. Corazón de tamaño normal. Dilatación de la aorta ascendente hasta 41 mm, sin cambios. Resto de los vasos mediastínicos de trayecto y calibre habitual. No se observa linfonodos mediastínicos aumentados de tamaño. Esqueleto torácico sin lesiones traumáticas ni infiltrativas evidentes. Nódulos tiroideos derechos de similares características. Esófago - entero anastomosis amplia, sin masas adyacentes.
IMPRESIÓN: Nódulos pulmonares bilaterales sin cambios significativos. Leve dilatación de aorta ascendente, sin cambios. Dra. [NOMBRE] Dr. [NOMBRE] INFORME PACIENTE PROTOCOLO SEGÚN RECIST V 1.1 LESIONES TARGET No hay. LESIONES NO TARGET Nº Órgano Subsitio Medidas 1 Pulmón LSI Presente (8 mm; imagen 49). Estable 2 Pulmón LSD Presente (4 mm; imagen 142). Estable 3 Pulmón LSI Presente (7 mm; imagen 41). Estable LESIONES NUEVAS No hay.